Informe de TC de tórax

Descripción de hallazgos:
Árbol tráqueo bronquial principal permeable con algunas secreciones en el tercio superior de la tráquea. Derrame pleural bilateral mayor a derecha sin realce al medio de contraste. Atelectasias parciales de ambos lóbulos inferiores. No se observan focos de condensación ni nódulos mayores a 4 mm. Corazón de tamaño normal. Ateromatosis de la arteria coronaria descendente anterior y la circunfleja. Tronco de la arteria pulmonar mide 32 mm. en su eje transverso y la aorta ascendente mide 36 mm. en el mismo eje. Resto de vasos mediastínicos de calibre conservado. Tortuosidad de la arteria descendente de la aorta descendente. Ateromatosis cálcica a nivel del arco aórtico y de los vasos supra y los troncos supraaórticos. No se observan linfonodos mediastínicos aumentados de tamaño. No se observan lesiones óseas traumáticas ni infiltrativas. Sonda enteral avanzada hacia estómago. Vía venosa yugular derecha con extremo distal en vena cava superior.

Impresión:
Derrame pleural bilateral leve a moderado. Atelectasias de lóbulos inferiores asociado al derrame. Dilatación leve del tronco de la arteria pulmonar. Leve derrame pericárdico.